TC de tórax

Hallazgos:
Vía aérea principal permeable. Tubo traqueal bien posicionado. Focos de condensación y atelectasia de gran parte de los lóbulos inferiores, sin cambios significativos. Los focos parcheados de vidrio esmerilado y de relleno alveolar de los lóbulos superiores y lóbulo medio han disminuido significativamente, persistiendo leve vidrio esmerilado y escaso engrosamiento septal. Derrame pleural bilateral moderado, mayor a derecha, similar a examen previo. Corazón y vasos del mediastino sin cambios. Catéter yugular izquierdo con extremo distal en vena cava superior. Resto sin variaciones.